Hallazgos: Árbol tráqueo-bronquial principal permeable. Pulmones regularmente insuflados. Atelectasia de los segmentos basales posteriores de ambos lóbulos inferiores y subsegmentaria a nivel del lóbulo medio. Bula subpleural en segmento basal posterior del lóbulo inferior derecho. Derrame pleural leve hacia los segmentos basales posteriores bilaterales. Grandes vasos mediastínicos de trayecto y calibre normal. Ateromatosis cálcica de arco aórtico y aorta descendente. Adenopatias pre-traqueales, de la ventana aorto pulmonar, sub carinales, y paracardiacas, sin formar conglomerados. Corazón de tamaño normal. Hemangioma vertebral de T10.
Impresión: Adenopatías mediastínicas y paracardiaca. Atelectasia y derrame pleural bibasal. Ateromatosis cálcica aórtica.